Tomografía computada de tórax
Descripción de hallazgos: Árbol tráqueo-bronquial principal permeable. Grandes vasos mediastínicos de trayecto y calibre normal. Vía venosa subclavia derecha con extremo distal en vena cava superior. Pulmones bien insuflados, sin sombras de condensación. Banda atelectásica basal posterior izquierda. Pequeño foco de condensación periférico en el segmento lingular superior, ya presente en tomografia computada previa de agosto del presente año. No se observa derrame pleural. No se observa linfonodos mediastínicos aumentados de tamaño. Corazón de tamaño normal. Sonda enteral visible hasta estómago.
Impresión diagnóstica: Pequeño foco de condensación periferico persistente en el segmento lingular superior. Posiblemente corresponde a un foco neumónico organizado.